TC DE TÓRAX
ANTECEDENTES CLÍNICOS: Sospecha de tromboembolismo pulmonar, dolor torácico y disnea, operada de apendicitis aguda hace 6 días.
DESCRIPCIÓN DE HALLAZGOS: Adecuado contraste de la arteria pulmonar y sus ramas. No se observa defectos de llene sugerentes de trombos. Tronco arterial pulmonar de calibre normal. Corazón de tamaño normal, sin derrame pericárdico. No se observa derrame pleural. No se identifica adenopatías mediastínicas. Aorta torácica de calibre conservado. Vía aérea principal permeable. No se observa focos de condensación ni nódulos pulmonares sospechosos. Esqueleto torácico sin lesiones destructivas ni traumáticas.
IMPRESIÓN: Sin evidencias de tromboembolismo pulmonar.